Informe de TC de tórax

Descripción de hallazgos:
Tráquea y bronquios principales permeables. Tubo endotraqueal a 6 cm de la carina aproximadamente. Grandes vasos mediastínicos de trayecto y calibre normal. Actualmente han diminuido las imágenes de condensación y árbol en brote observadas en ambos campos pulmonares en exámenes previos, predominando las áreas de destrucción pulmonar bronquiectasias e imágenes aéreas de paredes finas que podrían corresponder a neumatoceles. Ha disminuido en forma bilateral el derrame pleural siendo actualmente mayor a derecha. No se observa neumotórax. Ha disminuido el líquido en tejidos periesofágicos sin observar colecciones periesofágicas. También ha disminuido la densidad de los tejidos circundantes. Derrame pleural bilateral, de leve menor cuantía que en examen previo.

Impresión:
Disminución de los cambios inflamatorios alrededor del esófago. Regresión parcial de los signos de actividad del cuadro infeccioso pulmonar bilateral.